TC de tórax
Descripción de hallazgos: Tráquea y bronquios principales permeables. No se observan focos de condensación pulmonar ni nódulos mayores de 4 mm. Algunas opacidades lineares subpleurales y en banda del lóbulo inferior derecho, de aspecto atelectásico. Leve derrame pleural izquierdo y mínimo a derecha. Mínima cantidad líquido pericárdico. Corazón de tamaño normal. Grandes vasos mediastinicos de trayecto y calibre habituales. Placas de ateroma calcificados en aorta y en troncos supraaórticos. No se identifican linfonodos mediastinicos ni axilares mayores de 10 mm. Esqueleto torácico sin lesiones infiltrativas evidentes. Hernia hiatal por deslizamiento En los cortes visibles de abdomen superior se observan signos de daño hepático crónico y ascitis.
Impresión: Leve derrame pleural izquierdo y mínimo derecho. Mínimo líquido pericárdico. Ateromatosis aórtica y de vasos supraaórticos. Hernia hiatal.